TC de tórax
Hallazgos: Examen técnicamente adecuado, con buena opacificación de la arteria pulmonar y sus ramas. No se observan defectos de llene en el árbol arterial pulmonar compatibles con trombos. Tronco de la arteria pulmonar de 26 mm de diámetro. Cámaras cardiacas de tamaño conservado, con relación VD/VI < 1. Grandes vasos mediastínicos sin alteraciones. No se observan linfonodos mediastínicos aumentados de tamaño. Superficies pleurales y pericardio sin alteraciones. Árbol traqueo-bronquial principal permeable. Progresión del compromiso del parénquima pulmonar, actualmente presenta múltiples focos de condensación y algunas áreas de vidrio esmerilado con patrón en empedrado que comprometen todos los lóbulos pulmonares, predominio hacia los lóbulos inferiores. Además se observan algunas bronquiectasias, no visibles claramente en examen previo. Esqueleto torácico sin lesiones. Dilatación esofágica.
Impresión: Examen sin evidencias de tromboembolismo pulmonar Neumonía multifocal con patrón típico para COVID-19, con mayor compromiso del parénquima pulmonar con respecto a estudio previo. Dilatación esofágica. Resto sin modificaciones significativas.